Informe de TC de tórax

Hallazgos:
Escasa insuflación pulmonar. Tubo endotraqueal en buena ubicación. Tráquea y bronquios permeables. Contenido en tráquea distal y bronquio fuente derecho, que puede corresponder a secreciones. Se ha agregado derrame pleural bilateral laminar. No se identifican áreas de condensación. Opacidades en vidrio esmerilado en ambas bases pulmonares, posiblemente en contexto de hipoinsuflación. Corazón levemente aumentado de tamaño sin cambios. Calcificaciones coronarias sin variación. Stent en DA. Leve ateromatosis aortica. Calcificaciones en arterias subclavias y en carótida común izquierda. Pequeñas calcificaciones yugular derecha y en vena braquiocefálica sin cambios. Catéter venoso yugular izquierdo y epicutáneo izquierdos, con extremo distal en vena cava superior. No se han agregado adenopatías en mediastino. Escasas burbujas de gas en mediastino superior adyacente al esófago torácico alto. No se observan colecciones sugerentes de abscesos. Sonda enteral cursando por esófago con extremo distal en cámara gástrica. . Fracturas en cuerpos vertebrales dorsolumbares, sin variación. Leve ascitis en segmentos visibles del abdomen.

Impresión diagnóstica:
Mínimo neumomediastino adyacente al esófago torácico alto, que dado antecedentes puede estar en contexto traumático. No se identifican colecciones. Derrame pleural laminar bilateral. Ateromatosis aortocoronaria y de vasos supraaórticos. Resto sin cambios significativos.